Hallazgos: Examen técnicamente adecuado, con buena opacificación de la arteria pulmonar y sus ramas. Persiste defecto de llene, a nivel de la arteria pulmonar derecha en su bifurcación hacia los segmentos del lóbulo superior derecho, de leve menor tamaño respecto a examen previo. Tronco de la arteria pulmonar de 31 mm de diámetro. Relación VD/VI < 1. Traqueomegalia, sin cambios. Desviación del mediastino a derecha por disminución de volumen del pulmón derecho, sin cambios. Bronquiectasias quísticas y saculares bilaterales de mayor cuantía a derecha y en lóbulos inferiores, sin cambios. Patrón de atenuación en mosaico de perfusión bilateral extenso, sin cambios. Linfonodos mediastínicos aumentados de tamaño Corazón de tamaño normal.
Impresión: Tromboembolismo pulmonar derecho, de leve menor cuantía respecto a examen previo. Traqueomegalia y bronquiectasias sin cambios. Patrón en mosaico de perfusión, sin cambios.